Informe de TC de tórax

Antecedentes:
Nódulo pulmonar. Control. Se cuenta con tomografías previas para comparar del año 1015 de 1016.

Hallazgos:
Tráquea y bronquios permeables. Cambios cicatriciales derecho sin variaciones. Persiste un pequeño nódulo pulmonar triangular en el segmento superior del lóbulo inferior derecho (imagen 162), sin variaciones, de aspecto benigno. No se observan nódulos sospechosos. No se observa derrame pleural. Aorta torácica y arteria pulmonar de calibre conservado. Corazón de tamaño normal. Persiste un nódulo mediastínico para aórtico de 15 mm, sin variaciones al comparar con estudios anteriores. Linfonodos cervicales inferiores y axilares normales. Estructura ósea sin lesiones destructivas o infiltrativas.

Impresión diagnóstica:
Nódulo pulmonar derecho y nódulo mediastínico sin variaciones.